Informe de TC de tórax
Hallazgos: Examen limitado por marcado artefacto de movimiento respiratorio y adquisición en espiración. Árbol traqueo-bronquial principal permeable. Pulmones hipoinsuflados. Focos de condensación y atelectasia que comprometen gran parte del lóbulo inferior izquierdo y los segmentos basales del lóbulo inferior derecho. Algunos nódulos sólidos de hasta 7 mm en los lóbulos superiores y lóbulo medio. Engrosamiento del intersticio axial y septal bilateral. Derrame pleural bilateral, moderado a izquierda y leve a derecha, con densidad de líquido. Linfonodos supraclaviculares, axilares, mediastínicos paratraqueales superiores e inferiores y prevasculares aumentados de tamaño hasta 12 mm. Corazón aumentado de tamaño. Moderado derrame pericárdico. Grandes vasos mediastínicos de trayecto y calibre normal. Catéter central derecho con extremo ubicado en aurícula derecha. Extensa ascitis. Aumento difuso de la densidad del tejido adiposo subcutáneo, compatible con edema. Esqueleto sin lesiones destructivas.
Impresión diagnóstica: Focos de condensación bilaterales, compatibles con neumonia multifocal. Nódulos pulmonares bilaterales de naturaleza indeterminada, podrían estar en contexto inflamatorio-infeccioso. Signos de edema intersticial pulmonar. Derrame pleural bilateral y moderado derrame pericárdico. Adenopatías mediastínicas, axilares y supraclaviculares. Cardiomegalia. Ascitis severa.